Tomografía computada de tórax

Descripción de hallazgos:
Árbol traqueo-bronquial principal permeable. Opacidades multifocales con densidad en vidrio esmerilado, de predominio periférico, bilaterales. Algunas bandas atelectásicas subsegmentarias bilaterales. No se observa derrame pleural ni pericárdico. No se observa neumotórax. Corazón de tamaño normal. Grandes vasos mediastínicos de trayecto y calibre normales. Adenopatías mediastínicas y subcarinales, de hasta 15 mm de diámetro en el eje menor en la subcarinal. Esqueleto torácico sin rasgos de fractura recientes, ni lesiones óseas destructivas.

Impresión:
Compatible con neumonía multifical bilateral, con patrón altamente sugerente de infección por Covid -19. Adenopatías mediastínicas.